Tomografía computada de tórax
Hallazgos: Tubo traqueal bien posicionado, con su extremo a 5 cm. de la carina. Línea venosa central con su extremo en vena cava superior. Sonda gástrica con su extremo en estómago. El tronco de la arteria pulmonar mide 27 mm. No se observan defectos de llenado sugerentes de trombos hasta ramas segmentarias. Corazón de tamaño normal. Relación VD/VI menor a 1. No se observa derrame pericárdico. No se observan linfonodos mediastínicos mayores a 10 mm. Grandes vasos mediastínicos de calibre normal, permeables. Ateromatosis cálcica y elongación aórtica. La aorta ascendente mide 35 mm. y la aorta descendente 21 mm. Atelectasias de ambos lóbulos inferiores, con respeto del segmento superior del LID. En la periferia del segmento basal lateral del lóbulo inferior izquierdo se observa un área cuneiforme de base pleural, de alrededor de 19 mm., que no realza tras la administración de medio de contraste. En el segmento basal lateral del lóbulo inferior derecho se identifica un área de similares características, de 5 mm. Derrame pleural laminar bilateral.
Impresión: Atelectasia parcial en el LID y completa en el LII, con pequeñas áreas que no realzan sugerentes de infartos subsegmentarias. Derrame pleural leve.